Informe de TC de tórax

Hallazgos:
Se realiza TC de tórax sin contraste debido a que la presencia de una calcificación central en nódulo pulmonar de 8mm, no permite la evaluación de captación de medio de contraste de éste. Árbol tráqueo-bronquial principal permeable. Grandes vasos mediastínicos de trayecto y calibre normal. Pulmones bien insuflados, sin imágenes de condensación. Nódulo de 8 mm con calcificación central, en el segmento posterior del lóbulo superior derecho. Nódulo calcificado de 2 mm en el segmento lateral basal y otro subpleural de 3mm en el segmento posterior basal de lóbulo inferior izquierdo. Dos nódulos, uno calcificado de 2mm y otro subpleural de 2mm en el segmento superior del lóbulo inferior derecho. Nódulo calcificado de 4mm en el segmento latero basal del lóbulo inferior izquierdo. No se observa derrame pleural. No se observa linfonodos mediastínicos aumentados de tamaño. Corazón de tamaño normal.

Impresión:
Nódulos pulmonares de aspecto benigno.